Descripción de hallazgos: Árbol tráqueo-bronquial principal permeable. Pulmones bien insuflados, sin imágenes de condensación. Opacidades nodulares subpleurales paracisurales bilaterales, la mayor de 7 mm a izquierda, estables en tamaño. Nódulo sólido de 5 mm en segmento apical del lóbulo superior derecho, sin cambios. No se observa derrame pleural ni neumotórax. Grandes vasos mediastínicos de trayecto y calibre normales. Linfonodos mediastínicos de tamaño normal. Corazón de tamaño normal. Tornillos de fijación en cuerpos vertebrales C7 y T1. Pequeña hernia hiatal por deslizamiento.
Impresión: Nódulos pulmonares bilaterales, estables en tamaño, de aspecto benigno Pequeña hernia hiatal por deslizamiento.